TOMOGRAFÍA COMPUTADA DE TÓRAX
HALLAZGOS: Arbol traqueobronquial principal permeable. En el parénquima pulmonar no se encontró nódulos, ni signos de compromiso intersticial. No hay derrame pleural ni pericárdico. En el mediastino no se observa adenopatías, cabe consignar falta de representación tras la inyección de contraste del tronco venoso izquierdo, con abundantes colaterales desde la vena subclavia izquierda hacia la vena cava superior, la cual se observa permeable. No hay adenopatías mediastínicas. Aorta y arteria pulmonar de calibre normal. Corazón de tamaño normal.
IMPRESIÓN: Sin evidencias de diseminación intratorácica de su enfermedad de base. Falta de representación del tronco venoso izquierdo, con colaterales venosas regionales.